Descripción de hallazgos:
Árbol tráqueo bronquial principal permeable. Nódulo sólido adosado a cisura de 4 mm en el segmento lateral de la língula (Imagen 92). Mínimo enfisema centro lobulillar. Tenue retículo en el aspecto posterior de ambos lóbulos inferiores, probablemente por hipo insuflación. Superficies pleurales y pericardio sin alteraciones. Grandes vasos mediastínicos de trayecto y calibre normales. Corazón de tamaño normal. No se observan linfonodos mediastínicos aumentados de tamaño. Pequeña hernia hiatal por deslizamiento. No se observa lesiones óseas, traumáticas ni destructivas en el esqueleto torácico.

Impresión:
Nódulo sólido en la língula, con aspecto de linfonodo intrapulmonar Mínimo enfisema centro lobulillar.